Tomografía computada de tórax

Hallazgos:
Árbol traqueo bronquial principal permeable. Leve derrame pleural bilateral, mayor a derecha y atelectasias subsegmentarias bibasales. Pequeños nódulos pulmonares solidos bilaterales de 3-4 mm de diámetro, inespecíficos. Grandes vasos mediastínicos son de trayecto y calibre normal. . Picc line derecho con extremo distal en vena braquiocefálica derecha. Corazón de tamaño normal. Derrame pericárdico laminar. Ateromatosis cálcica en arco aórtico y aorta descendente. Adenopatías en grupos cervicales bajos izquierdas, paratraqueales bajas bilaterales, subcarinales, hiliar izquierda y retrocrurales bilaterales, la mayor de 12 mm. No se observan lesiones infiltrativas en esqueleto torácico. Espondilosis en columna dorsal.

Impresión diagnóstica:
Adenopatías cervicales bajas, mediastínicas, hiliar izquierda y retrocrurales que podrían estar en contexto de síndrome linfoproliferativo. Leve derrame pleural bilateral. Ateromatosis aórtica.